Tomografía computada de tórax
Hallazgos: Vía aérea principal permeable. Enfermedad pulmonar difusa caracterizada por extenza panalización periférica, de predominio en los lóbulos inferiores, asociada algunas bandas parenquimatosas gruesas y bronquiectasias por tracción. Opacidades de relleno alveolar periféricas en el segmento apicoposterior del lóbulo superior izquierdo. No se observa derrame pleural. Dilatación del tronco de la arteria pulmonar y sus ramas principales, el tronco mide 36 mm. Calcificaciones parietales aórticas y en el origen de la arteria subclavia izquierda. Hernia hiatal por deslizamiento. No se observa adenopatías mediastínicas. Corazón de tamaño normal. Calcificación del anillo mitral y de arterias coronarias. No se observa derrame pericárdico. Acuñamiento del cuerpo vertebral L1, con leve alteración del muro posterior vertebral. Acentuados cambios degenerativos vertebrales. No se observa lesiones óseas destructivas. Secuelas de fractura costal anterior derecha.
Impresión: Enfermedad pulmonar difusa fibrosante con patrón compatible con UIP. Pequeña área de relleno alveolar en el lóbulo superior izquierdo, que puede corresponder a foco neumónico. Signos de hipertensión pulmonar. Ateromatosis aortocoronaria. Hernia hiatal. Acuñamiento vertebral lumbar superior.